TOMOGRAFÍA COMPUTADA DE TÓRAX
HALLAZGOS: Árbol traqueo-bronquial principal permeable. No se identifica signos de enfermedad insterticial ni nódulos de carácter sospechoso. Opacidad parenquimatosa periférica retráctil en la língula, de aspecto residual. Bandas atelectásicas subsegmentarias bibasales. No se observa derrame pleural, pericárdico ni neumotórax. Corazón de tamaño normal. Grandes vasos mediastínicos de trayecto y calibre normales. No se observan linfonodos mediastínicos aumentados de tamaño. Linfonodos axilares bilaterales levemente aumentados de tamaño. Esqueleto torácico sin lesiones traumáticas ni infiltrativas evidentes.
IMPRESIÓN: Foco periférico de aspecto residual en la lingula. Leve aumento de tamaño de ganglios axilares, inespecífico.